TC de tórax

Descripción de hallazgos:
Vía aérea principal permeable. No se observa imágenes de condensación ni nódulos sospechosos mayores de 5 mm. Superficies pleurales y pericardio sin alteraciones. Corazón de tamaño normal. Grandes vasos mediastínicos de calibre y trayecto normales, permeables. El tronco de la arteria pulmonar mide 22 mm. No se observan linfonodos mediastínicos ni axilares aumentados de tamaño. No se identifican lesiones óseas destructivas.

Impresión:
Examen sin hallazgos patológicos.